TC de tórax

Hallazgos:
Árbol tráqueo-bronquial principal permeable. Grandes vasos mediastínicos de trayecto y calibre normal. Pulmones bien insuflados, sin imágenes de condensación. Atelectasia basal izquierda subsegmentaria. Opacidades mal definidas centrolobulillares, de predominio en los lóbulos superiores. Nódulo descrito en examen previo en relación al segmento medial del lóbulo medio permanece sin cambios. No se observa derrame pleural. No se observa linfonodos mediastínicos aumentados de tamaño. Corazón de tamaño normal.

Impresión:
Nódulo pulmonar de naturaleza indeterminada, sin cambios respecto a examen previo. Nodulos centrolobulillares mal definidos que pueden estar en contexto de neumonitis por hipersensibilidad ¿ toxicidad a drogas?